Tomografía computada de tórax

Hallazgos:
Tráquea y bronquios principales permeables, de calibre normal. Pulmones adecuadamente insuflados. Pequeños focos en vidrio esmerilado redondeados panlobares, de predominio periférico y basal. No se observa nódulos, derrame pleural ni neumotórax. No se observa linfonodos mediastínicos mayores de 10 mm. Corazón de tamaño normal. No se observa derrame pericárdico. Grandes vasos mediastínicos de trayecto y calibre normal. Esqueleto torácico sin lesiones infiltrativas ni traumáticas evidentes.

Impresión:
Hallazgos descritos son altamente sugerentes de neumonía por covid-19.